TOMOGRAFÍA COMPUTADA DE TÓRAX
HALLAZGOS: Examen técnicamente limitado por abundantes artefactos de movimiento. El árbol traqueobronquial principal se observa permeable. No se observan focos de condensación pulmonar. No se observa derrame pleural. Se observan linfonodos mediastínicos aumentados de tamaño. Ambos pulmones presentan algunas zonas de mayor atenuación posiblemente por hipoventilación. Pequeña colección líquida en la pared toraco-abdominal derecha por detrás del 6° al cartílago costal, de aproximadamente 4 x 1 cm de diámetro.